TC de tórax
Hallazgos: Vía aérea principal permeable. Leve engrosamiento difuso de las paredes bronquiales. No se observa focos de condensación ni de vidrio esmerilado, nódulos o derrame pleural. Grandes vasos mediastínicos permeables y de calibre normal. Corazón de tamaño normal, no se observa derrame pericárdico. No se identificaron adenopatías ni lesiones óseas de carácter agresivo.
Impresión: Sin hallazgos de significado patológico.